Hallazgos:
Tráquea y bronquio fuente izquierdo permeables. Contenido en tráquea y bronquio fuente derecho, con mayor obstrucción del árbol bronquial determinando oclusión a partir del bronquio fuente derecho hacia distal. La masa hiliar derecha persiste de similares características, sin embargo en control actual existe compromiso atelectásico prácticamente total del pulmón derecho. No han aparecido cavitaciones. No se observan imágenes categóricas de condensación. Derrame pleural bilateral, con aumento significativo a derecha, el cual actualmente es de moderada cuantía. Ha aparecido leve derrame pleural izquierdo. El nódulo pulmonar espiculado del segmento superior de la língula, no muestra cambios significativos. Atelectasia parcial del segmento basal posterior izquierdo. Dilatación del tronco arterial pulmonar, mide 32 mm. El compromiso de las ramas segmentarias de la arteria pulmonar derecha por la masa hiliar derecha, no muestra cambios significativos. Signos de trombosis parcial en vena cava superior con extensión a innominada. Catéter venoso yugular derecho con extremo distal en vena cava superior. Múltiples placas ateromatosas calcificadas en aorta y vasos supraaórticos. Corazón de tamaño normal, con leve cantidad de líquido pericárdico. Calcificaciones en vasos coronarios Persisten las adenopatías hiliares, paratraqueales y subcarinales de hasta 14 mm, sin cambios. Fracturas antiguas de arcos posteriores de 10° y 11° costillas izquierdas Fractura de aspecto reciente y parcialmente consolidada del arco posterior de la 6ta costilla derecha. Resto del estudio no muestra nuevos hallazgos significativos que consignar.

Impresión diagnóstica:
Se ha agregado atelectásica casi completa del pulmón derecho. Derrame pleural derecho de mayor cuantía, actualmente moderado. Ha aparecido leve derrame pleural izquierdo. Leve derrame pericárdico. Signos de trombosis parcial de la vena cava inferior y del tronco innominado. Fracturas costales izquierdas antiguas. Fractura del sexto arco costal derecho de aspecto reciente. Resto del estudio sin nuevos hallazgos.